Hallazgos:
Tráquea y bronquios fuente permeables. Masa de partes blandas hiliar derecha, sin cambios significativos. Han aparecido focos en vidrio esmerilado de aspecto " crazy paving" que compromete el segmento lateral del lóbulo medio, el segmento basal anterior y superior del lóbulo inferior derecho, otros pequeños focos de vidrio esmerilado en la periferia del lóbulo superior derecho y focos de condensación en los segmento basales de los lóbulos inferiores bilaterales. Nódulo pulmonar de 4 mm en el lóbulo medio (Imagen 91/175). Leve derrame pleural derecho Derrame laminar pericardico. Corazón de tamaño normal. Grandes vasos mediastínicos de calibre y trayecto conservado. Placas calcificadas en las paredes aórticas. Catéter venoso central izquierdo con reservorio ubicado en hemitórax izquierdo, y extremo distal en vena cava superior. Esófago dilatado, sin cambios respecto a tomografía previa. No se observa linfonodos mediastínicos aumentados de tamaño No han aparecido nuevas lesiones líticas costales, esternales y en vértebras dorsales.

Impresión diagnóstica:
Las opacidades pulmonares descritas sugieren corresponder a focos infecciosos. Leve derrame pleural derecho Masa hiliar derecha sin cambios